TC de tórax
Hallazgos: Tráquea y bronquios principales permeables. Opacidades en vidrio esmerilado periféricas en el lóbulo inferior derecho y el lóbulo medio. La del lóbulo superior derecho se asocia a un leve dilatación vascular. Disminución global de volumen en el lóbulo inferior derecho. Bandas atelectásicas en los segmentos basales de los lóbulos inferiores, subpleurales. Tortuosidad y dilatación de ramas segmentarias y subsegmentarias en los lóbulos inferiores, particularmente a derecha, que alcanzan hasta la periferia, sin una evidente comunicación venosa. No se observa derrame pleural. Corazón de tamaño normal. Calcificaciones coronarias. Derrame pericárdico laminar. Aorta de calibre normal. Placas ateromatosas calcificadas de la aorta y de vasos supraaórticos. Tronco pulmonar mide 35 mm de diámetro. La rama derecha e izquierda miden 32 mm. Linfonodos mediastínicos de tamaño normal. Leve acuñamiento anterior de los cuerpos vertebrales de T12 y L2. Tiroides levemente aumentada de tamaño, con calcificaciones en lóbulo derecho.
Impresión: Focos de vidrio esmerilado inespecíficos para neumonía covid. Dilatación de arterias pulmonares sospechoso de hipertensión pulmonar. Tortuosidad y dilatación hasta la periferia pulmonar en los lóbulos inferiores. No puedo descartar pequeñas malformaciones arteriovenosas.